INFORME DE TC DE TÓRAX

HALLAZGOS:
Árbol tráqueo-bronquial principal permeable. Grandes vasos mediastínicos de trayecto y calibre normal. Pulmones bien insuflados, sin imágenes de condensación. En lóbulos superiores se observa presencia de algunas imágenes aisladas de enfisema centrolobulillar y áreas en vidrio esmerilado. En el segmento apicoposterior del LSI se observan dos nódulos, el mayor de 6 mm. No se observa derrame pleural. No se observa linfonodos mediastínicos aumentados de tamaño. . Corazón de tamaño normal. Leve cantidad de líquido pericárdico. En abdomen visible se observa imagen hipodensa en el segmento VII del hígado de 5 cm.

IMPRESIÓN DIAGNÓSTICA:
Mínimas imágenes de enfisema centrolobulillar en ambos lóbulos superiores. Nódulos pulmonares izquierdos de naturaleza indeterminada. Leve cantidad de derrame pericárdico. Quiste hepático con tabiques en su interior. Se sugiere estudiar en forma dirigida.